TC de tórax
Hallazgos: Árbol traqueo-bronquial principal permeable. Pulmones adecuadamente insuflados, sin imágenes de condensación ni nódulos sospechosos. Superficies pleurales y pericardio sin alteraciones. Corazón de tamaño normal. Grandes vasos mediastínicos de trayecto y calibre normales. No se observan linfonodos mediastínicos o hiliares aumentados de tamaño. Esqueleto torácico sin evidencia de lesiones destructivas. Cambios degenerativos de la columna dorsolumbar, con nódulos de Schmorl en relación a las plataformas vertebrales y osteofitos marginales.
Impresión: Sin hallazgos sugerentes de diseminación torácica.